TC de tórax
Hallazgos: Tráquea y bronquios principales permeables, se ven completamente ocupados los bronquios lobares de la língula y lóbulo superior izquierdo y el segmentario superior del lóbulo inferior ipsi lateral, el contenido de estos bronquios es hipodenso. Se ve condensación de gran parte del campo pulmonar izquierdo, con pequeñas áreas ventiladas a nivel de lóbulo inferior y segmento anterior del lóbulo superior. El resto del parénquima pulmonar presenta densidad tomográfica y realce con el contraste marcadamente heterogéneo, con extensas áreas hipodensas sugerentes de áreas de infiltración o necrosis. En el espesor de estas condensaciones las ramas de la arteria pulmonar presentan lumen irregular, con áreas estenóticas, lo que también es evidente a nive de las ramas venosas pulmonares. Ocupacion del espacio pleural izquierdo, con contenido heterogeneo y areas de impregnacion con el medio de contraste. El campo pulmonar derecho expandido, sin áreas de condensación ni nódulos y con su árbol bronquial permeable. Corazón muestra aumento de tamaño de las aurículas, hay una válvula protésica aórtica. No observo derrame pericárdico significativo. Dilatación de la aorta ascendente hasta 4 cm, calcificaciones en el arco aórtico. El esófago torácico de características normales. Fracturas costales consolidadas a izquierda. Esternotomía con cerclaje de alambre, continuo.
Impresión: Extensa opacidad parenquimatosa pulmonar a izquierda, que por las características de realce y alteración de los lumenes vasculares, como primera posibilidad plantea un proceso infiltrativo, con áreas de necrosis. Oclusión de los lúmenes bronquiales lobar, superior y lingular a izquierda. Ocupacion del espacio pleural izquierdo, con areas de liquido encapsulado. Dilatación de la aorta ascendente, válvula protésica.